Informe de TC de tórax
Descripción de hallazgos: Gran masa mediastínica de 13 cms, mal delimitada, con realce heterogéneo y áreas hipodensas en su espesor, que ha aumentado de tamaño con respecto a examen previo, actualmente se extiende hacia anterior del tronco de la arteria pulmonar. Persisten focos de condensación nodulares periféricos en el lóbulo superior y áreas en vidrio esmerilado de distribución central en el lóbulo medio. Ascenso del hemidiafragma derecho. Compromiso rama arterial pulmonar para el lóbulo superior por la masa mediastínica. Se observa pérdida de definición de la vena cava superior, la que es filiforme, con reperfusión a nivel de la aurícula derecha. Falta de representación de la vena subclavia izquierda, sugerente de secuela de trombosis. No se observan los trombos de la vena yugular y braquicefálica izquierdos, antes descritos. Grandes vasos mediastínicos de calibre normal, la aorta ascendente mide 26 mm y el tronco de la arteria pulmonar mide 25 mm. Desarrollo de circulación venosa colateral en la pared torácica derecha y a nivel mediastínico, drenando hacia vena cava inferior. Leve derrame pleural a derecha, menor que en estudio previo. No se observa neumotórax. Estabilidad en los linfonodos supraclaviculares y mediastínicos bilaterales. Corazón de tamaño normal. No se observa derrame pericárdico.
Impresión diagnóstica: Masa mediastínica superior de mayor tamaño que en estudios previos, con compromiso de arteria pulmonar para el lóbulo superior y vena cava superior, la cual prácticamente no presenta flujo. Focos de condensación y opacidades en vidrio esmerilado pulmonares derechos de similar extensión. Trombosis venosa no reciente yugular subclavia izquierda proximal, se han resuelto los trombos de la subclavia izquierda distal, yugular interna y tronco venoso. Leve derrame pleural derecho.